Descripción de hallazgos:
Se ha retirado uno de los tubos de drenaje izquierdo y el otro se encuentra insinuado en el tórax. Ha disminuido el derrame pleural, particularmente el componente intracisural y actualmente el derrame es leve y se ubica en la región basal. La pleura persiste engrosada. No se observa neumotórax. Atelectasia del parénquima adyacente del lóbulo inferior. No se observan focos de condensación. No se observa linfonodos mediastínicos aumentados de tamaño. Grandes vasos sin cambios. Corazón de tamaño normal.

Impresión diagnóstica:
Derrame pleural izquierdo leve y engrosamiento pleural.